Tomografía computada de tórax

Hallazgos:
Árbol traqueo-bronquial principal permeable. Algunas bronquiectasias cilíndricas aisladas en lóbulos superiores y lóbulo inferior izquierdo. Bandas atelectásicas bibasales. Grandes vasos mediastínicos de trayecto y calibre normales. Ateromatosis cálcica aórtica en arco y porción descendente y en el tronco braquiocefálico. Persistencia del ganglio paratraqueal inferior izquierdo aumentado de tamaño, mide 12 mm, sin cambios respecto a examen previo. No se observa imágenes de condensación ni nódulos mayores de 4 mm. Superficies pleurales y pericardio sin alteraciones significativas. Corazón de tamaño normal. Esqueleto torácico sin lesiones traumáticas ni infiltrativas evidentes. Reservorio de quimioterapia en vena yugular derecha con extremo distal en VCS.

Impresión:
Adenopatía paratraqueal izquierda, sin cambios. Bronquiectasias bilaterales.